HALLAZGOS:
Árbol tráqueo bronquial principal permeable. No se observa imágenes de condensación. Nódulo calcificado de 5 mm basal posterior derecho, sin cambios, benigno. Nódulo subpleural en el segmento posterior del lóbulo superior derecho, de 6 mm, sin cambios respecto a estudio previo. No se observa derrame pleural. Grandes vasos supra-aórticos y mediastínicos de trayecto y calibre conservado. Corazón de tamaño normal. Pericardio sin alteraciones. No se observan adenopatías mediastínicas. Persisten las engrosamientos pleurales focales bilaterales, con calcificaciones a derecha, sin variaciones. No se observa lesiones traumáticas ni destructivas.

IMPRESIÓN:
Examen sin variaciones respecto a estudio previo.